Hallazgos: Vía aérea principal permeable. Focos de vidrio esmerilado parcheados bilaterales de distribución periférica, con leve predominio basal y a derecha. No se observa derrame pleural. Nódulo calcificado en el segmento anterior del lóbulo superior derecho, benigno. Aumento difuso de tamaño de la glándula tiroides, con densidad heterogénea y calcificaciones pequeñas, se extiende al mediastino hasta el nivel del arco aórtico, determinando compresión leve de la pared anterior de la tráquea, se acompaña de algunos linfonodos peritiroideos. Grandes vasos mediastínicos de calibre normal. Calcificaciones aórticas y en arterias coronarias. Corazón de tamaño normal. No se observa derrame pericárdico. Linfonodos mediastínicos menores de 10 mm. Sin lesiones óseas de carácter agresivo. Fracturas con signos de consolidación en evolución del tercer y cuarto arcos costales anteriores derechos no desplazadas. Cambios degenerativos acromioclaviculares derechos. Secuelas de fracturas costales anteriores izquierdas. Cálculos calcificados en el lumen vesicular. Calcificaciones puntiformes en ambas glándulas mamarias.
Impresión diagnóstica: Hallazgos tomográficos altamente sugerentes de neumonía por Covid 19. Bocio difuso endotorácico. Ateromatosis aortocoronaria. Colelitiasis.